Hallazgos:
Examen técnicamente adecuado, con buena opacificación de la arteria pulmonar y sus ramas. No se observa defectos de llene sugerentes de trombos. Tronco de la arteria pulmonar de calibre normal, mide 27 mm. Grandes vasos mediastínicos permeables y de calibre normal. Cámaras cardíacas de tamaño conservado, con relación VD/VI < a 1. No se observa derrame pericárdico. Superficies pleurales sin alteraciones. No se han agregado adenopatías mediastínicas. Vía aérea central permeable. Significativa mayor extensión del compromiso parenquimatoso pulmonar, con marcado aumento de las áreas en vidrio esmerilado, algunas asociadas a engrosamiento septal. Disminución de densidad de las condensaciones visibles en lóbulos inferiores y lóbulo superior derecho, actualmente corresponden predominantemente a vidrio esmerilado. Han aparecido nuevos focos de condensación en ambos lóbulos superiores, mayor a izquierda, asociados a dilataciones bronquiolares. No se observa lesiones óseas de aspecto agresivo.

Impresión diagnóstica:
Sin evidencia de tromboembolismo pulmonar. Mayor extensión del compromiso parenquimatoso pulmonar, con cambio en el patrón de las condensaciones y signos de organización actuales.